Tomografía computada de tórax
Hallazgos: Adecuado contraste arteria pulmonar y sus ramas principales. No se observa defectos de llene sugerentes de trombos. Tronco arteria pulmonar de calibre normal, mide 24 mm. Corazón aumentado de tamaño, a expensas de las cámaras izquierdas. Extensas calcificaciones en arterias coronarias. No se observa derrame pericárdico. Aorta torácica de calibre normal, con extensas calcificaciones parietales. Linfonodos mediastínicos de hasta 10 mm en el eje menor. Derrame pleural bilateral, moderado a derecha y leve a izquierda. Vía aérea principal permeable. Tubo traqueal a 22 milímetros de la carina. Secreciones en el lumen de la tráquea distal. Atelectasia parcial de los lóbulos inferiores y regiones posteriores de los lóbulos superiores. Leve engrosamiento septal y algunas opacidades en vidrio esmerilado pulmonares perihiliares. Catéter yugular derecho con extremo distal en vena cava superior. Sonda enteral avanzada a abdomen. Foco esclerótico en el octavo arco costal derecho, inespecífico.
Impresión: Sin evidencias de tromboembolismo pulmonar. Cardiomegalia. Algunos signos de edema pulmonar. Derrame pleural bilateral.